Tomografía computada de tórax
Hallazgos: Árbol tráqueo-bronquial principal permeable. Grandes vasos mediastínicos de trayecto y calibre normal. Ateromatosis cálcica de la aorta y arterias coronarias. Pulmones bien insuflados, sin imágenes de condensación. Múltiples bandas atelectásicas subsegmentarias. Escasos fenómenos de fibrosis cortical periosteofitos de cuerpos vertebrales, en el lóbulo inferior derecho. Nódulo en vidrio esmerilado de 6mm en el segmento basal anterior del LID. No se observa derrame pleural. No se observa linfonodos mediastínicos aumentados de tamaño. Corazón de tamaño normal.
Impresión: Bandas atelectásicas subsegmentarias bibasales. Sin evidencias de enfermedad pulmonar difusa. Nódulo subsólido (vidrio esmerilado) en el lóbulo inferior derecho, de naturaleza indeterminada. Ateromatosis aórtica.